TC de tórax
Descripción de hallazgos: Vía aérea principal permeable. Leve engrosamiento bronquial difuso bilateral. Severo enfisema paraseptal y centrilobulillar de predominio en ambos lóbulos superiores, sin variaciones significativas con respecto a estudio previo. No se identifican imágenes de condensación ni nódulos pulmonares mayores de 5 mm. No se observa derrame pleural ni pericárdico. Corazón de tamaño normal. Ateromatosis coronaria calcificada. Grandes vasos mediastínicos de calibre normal. Ateromatosis calcificada en el arco aórtico y vasos supraaórticos. Linfonodos mediastínicos de tamaño conservado. Esqueleto torácico sin lesiones de aspecto agresivo. Hemangioma del cuerpo vertebral de T5. Cambios degenerativos intervertebrales multisegmentarios y leve aplastamiento del cuerpo vertebral de T7.
Impresión: Severo enfisema paraseptal y centrilobulillar de predominio en lóbulos superiores, sin variaciones significativas. Ateromatosis aortocoronaria y de vasos supraaórticos calcificada.